Tomografía computada de tórax
Descripción de hallazgos: Tráquea y bronquios permeables, de calibre normal. No se identifica áreas de condensación ni lesiones nodulares pulmonares. No se observa derrame pleural ni pericárdico. Corazón sin variación. Calcificaciones valvulares aórticas y de arterias coronarias. Arteria pulmonar de calibre normal. Aorta de calibre conservado, con calcificaciones parietales. Linfonodo retrocrural izquierdo de 10 mm. No se identifica otras adenopatías mediastínicas ni axilares. Secuelas de fracturas costales bilaterales. Fracturas flexocompresivas con acuñamiento anterior de cuerpos vertebrales de T8 y T11. Osteopenia difusa.
Impresión: Ateromatosis aortocoronaria. Acuñamientos vertebrales dorsales.